Informe de TC de tórax

Hallazgos:
Artefacto de movimiento respiratorio, lo que limita la interpretación de la imagen. Examen técnicamente adecuado, con buena opacificación de la arteria pulmonar y sus ramas. No se observan defectos de llene en el árbol arterial pulmonar compatibles con trombos. Tronco de la arteria pulmonar de 27 mm de diámetro. Aumento de tamaño de las cámaras cardiacas izquierdas, principalmente de la aurícula, con relación VD/VI < 1. Ateromatosis aortica y coronaria. No se observan linfonodos mediastínicos aumentados de tamaño. Derrame pleural leve bilateral. Pericardio sin alteraciones. Árbol traqueo-bronquial principal permeable. Pulmones hipoinsuflados. Engrosamiento septal liso bilateral asociado a opacidades de relleno alveolar más confluentes en los segmentos basales posteriores en forma bilateral. No se observa nódulos sospechosos mayores de 6 mm. Esqueleto torácico sin lesiones infiltrativas evidentes.

Impresión:
Examen sin evidencias de tromboembolismo pulmonar. Signos de edema pulmonar intersticial, con focos de condensación en los segmentos basales. Derrame pleural bilateral de leve cuantía. Cardiomegalia, a expensas de las cámaras izquierdas. Ateromatosis aorto-coronaria.